TC de tórax
Hallazgos: Vía aérea central permeable. Engrosamiento de las paredes bronquiales. Impactaciones mucosas en lóbulos inferiores. Focos de condensación en segmentos basales posteriores de ambos lóbulos inferiores, asociado a otros pequeños focos de condensación peribroncovasculares y a pequeños nódulos centrolobulillares, algunos con distribución en árbol en brote, en lóbulo medio y en restantes segmentos basales. Moderado a severo enfisema centroacinar y paraseptal, de predominio en lóbulos superiores. No se observa derrame pleural. Corazón de tamaño normal. No se observa derrame pericárdico. Calcificaciones coronarias. Grandes vasos mediastínicos de trayecto calibre normales. Placas de ateroma en aorta y troncos supraaórticos. Adenopatías paratraqueales inferiores de hasta 10 mm, paratraqueal superior derecha de 10 mm, subcarinales de hasta 12 mm, prevascular de 8 mm e hiliares de hasta 7 mm. No se observa lesiones óseas destructivas.
Impresión: Focos de condensación y signos de bronquiolitis infecciosa en ambos lóbulos inferiores y lóbulo medio, asociado a adenopatías mediastínicas e hiliares de aspecto reactivo. Moderado a severo enfisema pulmonar. Ateromatosis aortocoronaria y de troncos supraaórticos.